TOMOGRAFÍA COMPUTADA DE TÓRAX

HALLAZGOS:
Arbol traqueobronquial principal permeable. Persisten sin cambios nódulos de 5 mm en segmento superior del lóbulo inferior derecho y nódulo de 3 mm en el segmento lateral del lobulo medio, . No se observan focos de condensación. Opacidades en vidrio esmerilado y otras reticulares periféricas más acentuadas hacia la base pulmonar izquierda, donde se conforman pequeños focos de relleno alveolar perifèricos. No se observa derrame pleural ni neumotórax. No se observan linfonodos mediastínicos mayores a 10 mm. Grandes vasos mediastínicos permeables y de calibre conservado. Corazón de tamaño normal.

IMPRESIÓN:
Nódulos pulmonares de naturaleza indeterminada, estables. Compromiso pulmonar insterticial difuso con leve aumento del componente de relleno alveolar respecto a examen anterior.